TC de tórax

Hallazgos:
Vía aérea traqueal y bronquial permeables. Pulmones bien insuflados. Se identifican áreas de patrón reticular centro lobulillo de distribución periférica con gradiente ápico basal con predominio en las bases y presencia de panal de abeja a este nivel y bronquiectasias por tracción. No identifico nódulos significativos. No se visualizan áreas de condensación. Corazón de tamaño normal. Ateromatosis aórtica. Con leve derrame pericárdico laminar. No se observa derrame pleural. Esqueleto torácico sin alteraciones.

Impresión diagnóstica:
Enfermedad pulmonar difusa con patrón consistente con UIP asociado a colagenopatia. Derrame pericárdico laminar.